TC de tórax
Hallazgos: Traquea y bronquios principales permeables. Se observa permeabilidad de bronquios para segmentos basales del lóbulo inferior derecho, el cual se observa ligeramente más expandido que en examen previo. Ya no es visible la lesión quística descrita en examen previo. En su lugar se observa leve cantidad de líquido libre asociado a algunas burbujas aéreas, sin los caracteres de colección actual asociado a defecto diafragmático a este nivel. Tubo de drenaje ingresando por pared lateral derecha con su extremo distal en el parénquima de lóbulo medio. Mínimo derrame pleural derecho asociado a leve neumotórax, sin signos de loculación actual. Se observa tubo de drenaje en espacio pleural derecho, bien posicionado. Múltiples condensaciones asociadas a focos de relleno en vidrio esmerilado en todo el campo pulmonar derecho ya algunos focos de condensación en campo pulmonar izquierdo, de predominio hacia el ápex. Leve derrame pleural izquierdo asociado a condensación atelectásica del lóbulo inferior, sin cambios significativos. Grandes vasos de configuración y calibre normal. Corazón de tamaño conservado. Linfonodos mediastínicos aumentados de tamaño, miden hasta 12 mm.
Impresión: Múltiples focos de relleno alveolar bilaterales que pudieran estar en el contexto de neumonia multifocal. Leve hidroneumotórax derecho sin signos de loculación. Pequeño defecto anterolateral del diafragma que comunican el abdomen con la cavidad pleural. Leve derrame pleural izquierdo asociado a condensación atelectásica del lóbulo inferior.